TC de tórax
Descripción de hallazgos: Vía aérea principal permeable. Derrame pleural derecho leve e izquierdo moderado, sin signos de organización, con densidad de agua. Atelectasia completa del lóbulo inferior izquierdo y parcial del lóbulo superior izquierdo y lóbulo inferior derecho. Catéter yugular izquierdo con extremo distal en el tercio medio de la vena subclavia izquierda. Este vaso venoso presenta menor densidad del contraste, a pesar de no ser una adquisición en fase venosa, se observa varias burbujas de gas alrededor de ésta, aumento de volumen e hiperdensidad espontánea de las partes blandas adyacentes, que se extiende a la región axilar ipsilateral. Destaca dilatación asimétrica de la vena yugular externa, inespecífica. No se observa signos de sangrado activo. La arteria subclavia izquierda está permeable y de calibre normal. Restantes grandes vasos del mediastino de calibre normal y permeables. Catéter axilar derecho con extremo distal en vena cava superior. Corazón de tamaño normal, no se observa derrame pericárdico. Algunos linfonodos mediastínicos menores de 10 mm. Várices periesofágicas. Acuñamiento de cuerpos vertebrales T8 y T10.
Impresión diagnóstica: Moderado derrame pleural izquierdo y leve a derecha. Atelectasia del lóbulo inferior izquierdo. Cambios inflamatorios y hematoma de partes blandas perivasculares de vena subclavia izquierda, que sugieren lesión parcial, sin evidencia de sangrado activo.